Tomografía computada de tórax

Descripción de hallazgos:
Tráquea y bronquios principales permeables. No se observa imágenes de condensación, derrame pleural ni nódulos pulmonares sospechosos. Leve enfisema paraseptal en lóbulos superiores y trazas de enfisema centrolobulillar. Tenues densidades reticulares intralobulillares corticales en el lobulo inferior derecho. Corazón de tamaño normal. No se observa derrame pericárdico. Grandes vasos mediastínicos de trayecto y calibre normales. Adenopatías hiliares derechas de hasta 11 mm, sin cambios. No se observa otros linfonodos mediastínicos mayores a 10 mm. Tiroides aumentada de tamaño con pequeños nódulos tiroideos bilaterales hipodensos. Leve aumento de densidad de los elementos posteriores del cuerpo vertebral T9 y discreta disminución de altura del aspecto posterior del cuerpo T10, sin cambios.

Impresión:
Adenopatías hiliares derechas sin cambios. Leve enfisema pulmonar. Compromiso intersticial subpleural en el LID con patrón indeterminado.